TC de tórax
Hallazgos: Examen técnicamente adecuado, con buena opacificación de la arteria pulmonar y sus ramas. Con artefactos de movimiento respiratorio. No se observa defectos de llene en el árbol arterial pulmonar compatibles con trombos. Tronco de la arteria pulmonar de 24 mm de diámetro. Cámaras cardiacas de tamaño conservado, con relación VD/VI < 1. Calcificaciones en arterias coronarias. Grandes vasos mediastínicos permeables, de calibre normal. Ateromatosis cálcica aortica y de vasos supraaórticos. No se observan linfonodos mediastínicos aumentados de tamaño. Pericardio sin alteraciones. Derrame pleural laminar derecho. Árbol traqueo-bronquial principal permeable. No se identifican imágenes de condensación ni nódulos sospechosos. Atelectasias subsegmentarias en el LM, Lingula y en los segmentos basales posteriores. Catéter tunelizado con extremo distal en auricula derecha. Extensa lesión osteolítica en el cuerpo vertebral de T3. Fractura con aplastamiento anterior del cuerpo vertebral de T2. Bazo aumentado de tamaño mide 130 mm de longitud.
Impresión diagnóstica: Examen sin evidencias de tromboembolismo pulmonar. Derrame pleural laminar derecho. Atelectasias subsegmentarias en el LM, língula y en los segmentos basales posteriores. Extensa lesión osteolítica del cuerpo vertebral de T3. Fractura con aplastamiento anterior del cuerpo vertebral de T2. Esplenomegalia.